TC de tórax
Descripción de hallazgos: Arbol traqueobronquial principal permeable. En el parénquima pulmonar no se visualiza nódulos, leve enfisema de distribución centrolobulillar. Fenómenos atelectásicos en ambas bases pulmonares. Derrame pleural bilateral, de moderada cuantía, similar a estudio previo. La aorta y la arteria pulmonar son de calibre normal, hay signos de anemia severa caracterizados por disminución de la densidad tomográfica del pool sanguíneo. No se visualiza adenopatías mediastínicas. Línea de sutura en el tercio inferior del esófago torácico, no observo otras alteraciones a nivel esofágico.
Impresión: Control de Ca gástrico, derrame pleural bilateral, de moderada cuantía.